INFORME DE TC DE TÓRAX

HALLAZGOS:
Vía aérea principal permeable. No se observa focos de condensación ni nódulos de aspecto sospechoso. Tampoco derrame pleural. Nódulo calcificado derecho, benigno. Grandes vasos mediastínicos permeables y de calibre conservado. Corazón de tamaño normal. No se observa derrame pericárdico. No se identificaron adenopatías. Sin lesiones óseas de carácter agresivo.

IMPRESIÓN DIAGNÓSTICA:
Sin hallazgos patológicos.